Descripción de hallazgos:
Árbol tráqueo-bronquial principal de calibre normal y permeable. Tenues opacidades pulmonares izquierdas en vidrio esmerilado, inespecíficas. Atelectasia pasiva masiva del pulmón derecho, asociado a extenso derrame pleural. Escaso parénquima pulmonar derecho ventilado, correspondiente a parte del segmento anterior y apical del LS. No se observa neumotórax. Aorta toráxica, troncos arteriales supra aorticos y arteria pulmonar de diámetro normal. Extensa ateromatosis calcica de aorta torácica. Corazón de tamaño normal, sin derrame pericardico significativo. No se observa linfonodos aumentados de tamaño en este estudio.

Impresión diagnóstica:
Extenso derrame pleural derecho, y atelectasia pasiva del pulmón ipsilateral. Tenues opacidades pulmonares izquierdas en vidrio esmerilado, inespecíficas. Ateromatosis calcica de aorta torácica.